TC de tórax

Hallazgos:
Examen con artefacto de movimiento, lo que dificulta la evaluación. Árbol traqueo bronquial principal permeable. Tubo endotraqueal a 3,6 cm de la carina. Se observan focos de atenuación en vidrio esmerilado bilaterales difusos de predominio en lóbulos superiores, asociado a pequeños focos de relleno alveolar bilaterales parchados. Derrame pleural bilateral mayor a derecha, donde se asocia condensación atelectásica del parénquima adyacente. Linfonodos mediastínicos de tamaño conservado. Grandes vasos mediastínicos permeables de calibre conservado. Corazón de tamaño normal. Esófago con sonda en su interior.

Impresión:
Los hallazgos descritos presentan en contexto de un síndrome de Distress respiratorio, asociado a derrame pleural bilateral mayor a derecha.